INFORME DE TC DE TÓRAX
HALLAZGOS: Tronco de la arteria pulmonar adecuadamente contrastado y permeable, mide aproximadamente 28 mm. No se observan defectos de llene sugerentes de trombos en sus ramas principales ni segmentarias. Corazón de tamaño normal. No se observan trombos intracavitarios. Árbol traqueo bronquial principal permeable. Pulmones sin imágenes de condensación. Pequeños nódulos pulmonares bilaterales de hasta 4 mm, completamente calcificados, de aspecto no agresivo. No se observa derrame pleural. No se observa linfonodos mediastínicos aumentados de tamaño. Osteofitos de vértebras torácicas con fibrosis secundaria del parénquima pulmonar adyacente. Ateromatosis de la aorta.
IMPRESIÓN: Examen negativo para TEP. Ateromatosis aórtica.